TC de tórax
Hallazgos: Árbol tráqueo-bronquial principal permeable. No se observa focos de condensación, pequeño nódulo de 3 mm en el segmento lateral del lóbulo medio y otro de 6 mm en el lobulo superior derecho adyacente al cayado de la vena acigos. Enfisema pulmonar centro-acinar moderado. Superficies pleurales y pericardio sin alteraciones. Corazón de tamaño normal. Grandes vasos mediastínicos de calibre y trayecto conservado. Calcificaciones parietales aórticas y en territorio arterias coronarias No se observa linfonodos mediastínicos aumentados de tamaño. Hernia hiatal por deslizamiento.
Impresión: Enfisema pulmonar moderado. Pequeños nódulos pulmonares sólido de naturaleza indeterminada. Ateromatosis aórtica y coronaria Hernia hiatal.